Informe de TC de tórax

Hallazgos:
Árbol-traqueo bronquial principal. Severo derrame pleural derecho, con atelectasia pasiva de los lóbulos medio e inferior. Atelectasia basal subsegmentaria izquierda. No se observan nódulos sospechosos. Corazón de tamaño normal. Pericardio sin alteraciones. Grandes vasos mediastínicos de trayecto y calibre conservados. No se observan linfonodos mediastínicos o hiliares mayores de 10 mm. Esqueleto torácico sin lesiones traumáticas ni destructivas.

Impresión:
Severo derrame pleural derecho asociado a atelectasia pasiva de los lóbulos medio e inferior, sospechoso de un compromiso secundario.